Hallazgos: Vía aérea principal permeable. Engrosamiento de paredes bronquiales. Atelectasia parcial de los lóbulos inferiores. Leve engrosamiento septal liso bilateral. Derrame pleural bilateral moderado, mayor a derecha. Aumento de calibre del tronco arteria pulmonar hasta 37 mm. Placas de ateroma calcificadas parietales aórticas y en troncos supraaórticos. Corazón aumentado de tamaño en forma global. Leve derrame pericárdico. No se observa adenopatías mediastínicas. Esqueleto torácico sin lesiones infiltrativas. Deformidad del cuerpo esternal. Nódulo renal derecho hipodenso de 23 mm, posiblemente quiste. Atrofia renal izquierda.
Impresión: Derrame pleural bilateral moderado, mayor a derecha. Algunos signos de edema intersticial. Cardiomegalia y leve derrame pericárdico. Dilatación de arteria pulmonar, sugerente de hipertensión pulmonar. Ateromatosis aórtica.